TC de tórax
Hallazgos: Tráquea y bronquios principales permeables. Neumotórax bilateral, el cual ha aumentado al comparar con tomografía previa (3 de noviembre). Tubo pleural dirigido a la región apical en ambos hemitórax, y otro en la base izquierda. Colapso parcial de ambos pulmones, se reconoce varios focos nodulares de relleno alveolar, en lóbulo superior izquierdo, y lóbulo inferior derecho. Derrame pleural leve bilateral. Moderado engrosamiento difuso, liso, de las hojas pleurales, presencia de algunas adherencias especialmente en vértice izquierdo. Sutura de alambre en relación al tercio inferior del esternón. Moderado enfisema de las partes blandas del hemitórax inferior derecho. Reservorio subcutáneo en pared torácica superior derecha catéter con extremo distal en la región atrio ventricular derecha, vía venosa central subclavia derecha con extremo distal en vena cava superior. Corazón y estructuras vasculares del mediastino desplazadas hacia la izquierda. En este estudio no contrastado no se reconoce masas o adenopatías mediastínicas. Resto sin cambios significativos.